Informe de TC de tórax

Hallazgos:
Adquisición en espiración. Disminución significativa de la desviación del mediastino. Tráquea permeable. En este estudio se observa permeabilidad bronquial principal izquierda, con escasas secreciones. Severo enfisema pulmonar, con grandes bulas, especialmente en lóbulo inferior derecho. Expansión del lóbulo superior izquierdo. Persiste compromiso del lóbulo inferior izquierdo con extensa área hipodensa que ocupa casi todo el parénquima, de 89 x 59 mm. Significativa disminución del empiema pleural izquierdo. Persiste imagen sugerente de fístula bronco-pleural. Escasas burbujas de aire en la pleura. Tubo de drenaje pleural izquierdo con extremo en cavidad pleural póstero-basal. Calcificaciones pleurales apicales. Nódulo de 6 mm en el segmento anterior del lóbulo inferior derecho, sin cambios (imagen 112). Pericardio sin alteraciones. Corazón de tamaño normal. Ateromatosis aórtica y de arterias coronarias. Tronco de la arteria pulmonar de 28 mm y dilatación de ramas izquierdas. Resto de grandes vasos mediastínicos de trayecto y calibre normales. Adenopatías paratraqueales superiores e inferiores izquierdas e hiliares izquierdas de hasta 13 mm, sin cambios significativos. Esqueleto torácico sin lesiones traumáticas ni infiltrativas evidentes.

Impresión:
Absceso pulmonar en el lóbulo inferior izquierdo, con fístula broncopleural y empiema. Significativa reexpansión del lóbulo superior izquierdo. Adenopatías mediastínicas e hiliares izquierdas. Severo enfisema pulmonar. Resto del examen sin cambios significativos.